TOMOGRAFÍA COMPUTADA DE TÓRAX

DESCRIPCIÓN DE HALLAZGOS:
Cáncer de páncreas. Se compara con examen de marzo de 2019. Hallazgos. Vía aérea principal permeable. Persisten los cambios fibróticos periféricos pulmonares bilaterales de predominio basal, de similar extensión. Enfisema pulmonar paraseptal leve y centrolobulillar moderado. Pequeños focos de relleno alveolar adyacentes a enfisema en el lóbulo superior derecho y segmento superior del lóbulo inferior izquierdo, que no han variado significativamente. Tampoco hay variaciones en número ni tamaño de los nódulos y opacidades nodulares pulmonares bilaterales, siendo la de mayor tamaño la del segmento basal posterior del lóbulo inferior izquierdo, de 9 mm. No se observa derrame pleural. Grandes vasos mediastínicos permeables. Dilatación de la aorta ascendente, mide 42 mm. Calcificaciones parietales aórticas y en troncos supraaórticos. Reservorio de quimioterapia pectoral derecho, con extremo de catéter en vena cava superior. Corazón de tamaño normal, no se observa derrame pericárdico. Calcificaciones coronarias y en el plano valvular aórtico. Calcificación subpleural basal derecha, benigna. No se observaron adenopatías según criterio de tamaño. Esqueleto sin lesiones de carácter agresivo.

IMPRESIÓN DIAGNÓSTICA:
Estabilidad de los nódulos y opacidades nodulares pulmonares bilaterales y del compromiso fibroso pulmonar. Enfisema pulmonar. Dilatación de aorta ascendente. Ateromatosis aortocoronaria.